TC de tórax
Hallazgos: Árbol tráqueo-bronquial principal permeable. Grandes vasos mediastínicos de trayecto y calibre normales. Aorta ascendente mide 31 mm, y su porción descendente alcanza los 24mm. El tronco de la arteria pulmonar mide 19 mm. Calcificaciones parietales aorticas. Pulmones bien insuflados, sin imágenes de condensación. Pequeños nódulos pulmonares bilaterales menores de 4 mm, sin cambios. No se observa derrame pleural. No se observa linfonodos mediastínicos aumentados de tamaño. Corazón de tamaño normal.
Impresión: Aterosclerosis aortica. Pequeños nódulos pulmonares bilaterales sin cambios.